INFORME DE TC DE TÓRAX
ANTECEDENTES: Pectus excavatum.
HALLAZGOS: Tráquea y permeables. No se observan focos de condensación ni nódulos mayores de 3 mm. No se observa derrame pleural. Aorta torácica y arteria pulmonar de calibre conservado. Corazón desviado a izquierda. Linfonodos hiliares mediastino de tamaño normal disminución del diámetro anteroposterior del tórax en la región inferior con un índice de Haller de 3,2. Rotación horaria del cuerpo esternal.
IMPRESIÓN: Pectus excavatum.